Tomografía computada de tórax

Hallazgos:
No se observan imágenes categóricas de tromboembolismo. El tronco de la arteria pulmonar mide 3,2 cm a nivel del tronco. Corazón aumentado de tamaño a expensas principalmente de las cavidades derechas, lo que se asocia a significativa dilatación de la vena cava inferior y congestión venosa en el parénquima hepático. No se observa derrame pericárdico. Aorta con calcificaciones parietales en el cayado, al igual que en las arterias coronarias. No se observa linfonodos hiliares o mediastínicos aumentados de tamaño. Traquea y bronquios permeables y de calibre normal. Leve derrame pleural bilateral mayor a derecha asociado a discreta condensación subpleural basal posterior derecha. No se observan nódulos pulmonares. Aumento de tamaño de la glándula tiroides especialmente del lado izquierdo, con desplazamiento de la tráquea al lado contralateral. Electrodos marcapasos ubicados en aurícula y ventrículo derecho.

Impresión:
Examen sin hallazgos de tromboembolismo pulmonar. Corazón aumentado de tamaño a expensas principalmente de las cavidades derechas. Leve derrame pleural bilateral mayor a derecha. Ateromatosis aórtica y de arterias coronarias. Bocio.